TOMOGRAFÍA COMPUTADA DE TÓRAX
HALLAZGOS: Arbol tráqueo bronquial permeable. Pulmones adecuadamente insuflados, bandas atelectásicas lineales en ambos lóbulos inferiores. No se identifican focos de condensación pulmonar ni nódulos pulmonares. No hay neumotórax ni derrame pleural. Los vasos mediastínicos principales de configuración y calibre habitual Adenopatías subcarinales de hasta 18 mm., una de ellas con centro hipodenso. Corazón de tamaño normal. Varices esofagicas inferiores.
IMPRESIÓN: Adenopatías mediastinicas, una de ellas con necrosis central. Algunas bandas atelectásicas lineales basales bilaterales, inespecíficas. Varices esofagicas.